Informe de TC de tórax

Hallazgos:
Se logra adecuado contraste a nivel de arteria pulmonar y ramas segmentarias. No se observan defectos de llene sugerentes de trombos. Arteria pulmonar a nivel de la bifurcación aumentada de calibre, mide 32 mm y dilatación de sus principales ramas. Corazón aumentado de tamaño, con relación VD/VI mayor a 1. Árbol tráqueo-bronquial principal permeable. Grandes vasos mediastínicos de trayecto y calibre normal. Pulmones bien insuflados, sin imágenes de condensación. Se observan 2 nódulos pulmonares, ambos de 3 mm, en segmento superior y segmento basal anterior del lóbulo inferior derecho. No se observa derrame pleural. No se observa linfonodos mediastínicos aumentados de tamaño.

Impresión:
Aumento de calibre de la arteria pulmonar concordante con el antecedente de hipertensión pulmonar. No se observan signos de TEP.